Tomografía computada de tórax
Hallazgos: Árbol traqueo-bronquial permeable. No se observa condensaciones. Pequeño nódulo sólido de 3 mm en la língula (imagen 147) y otro de 2 mm en el segmento superior del lóbulo inferior izquierdo (imagen 148). Finas densidades lineales subpleurales en el lóbulo medio, inespecíficas. Superficie pleural y pericardio sin alteraciones. Corazón de tamaño normal. Aorta con calcificaciones en sus paredes. Defectos de llene centrales en ramas de la arteria pulmonar para los segmentos basales anterior y lateral del lóbulo inferior derecho compatibles con trombos, en este estudio no angiográfico. Resto de los grandes vasos mediastínicos de trayecto y calibre normal. No se observa linfonodos mediastínicos mayores de 10 mm. Esqueleto sin lesiones infiltrativas. Fracturas costales anteriores bilaterales, con signos de consolidación en evolución. Tiroides aumentada de tamaño a expensas del lóbulo izquierdo, con nódulos hipodensos bilaterales, destacando un nódulo a izquierda que se extiende al mediastino superior de 24 mm. Pequeña hernia hiatal por deslizamiento.
Impresión diagnóstica: Pequeños nódulos pulmonares izquierdos de naturaleza indeterminada. Tromboembolismo pulmonar segmentario derecho, de aspecto reciente, sin signos de sobrecarga ventricular. Ateromatosis aortica calcificada. Bocio nodular. Fracturas costales bilaterales. Pequeña hernia hiatal.